TC de tórax

Hallazgos:
Árbol tráqueo-bronquial principal permeable. Grandes vasos mediastínicos de trayecto y calibre normal. Persiste importante neumotórax izquierdo con colapso y condensación del lóbulo inferior izquierdo y expansión parcial del lóbulo superior, sin desviación mediastínica ni aplanamiento del diafragma. En el vértice del pulmón izquierdo se identifican dos pequeñas formaciones quísticas subpleurales no mayores de 5 mm. Tubo de pleurostomía ingresando por tercio medio de hemitórax izquierdo. Pulmón derecho bien insuflado, sin imágenes de condensación ni nódulos. Leve enfisema subcutáneo de la pared toráxica izquierda No se observa derrame pleural. No se observa linfonodos mediastínicos aumentados de tamaño. Corazón de tamaño normal.

Impresión:
Persistencia de importante neumotórax a izquierda, con colapso del lóbulo inferior izquierdo y expansión parcial del lóbulo superior. Tubo de pleurostomía bien situado. Leve enfisema subcutáneo de la pared toráxica izquierda